Hallazgos:
Árbol tráqueo-bronquial principal permeable, con algunas secreciones bronquiales. Grandes vasos mediastínicos de trayecto y calibre normal. Pulmones bien insuflados, sin imágenes de condensación. Pequeños nódulos pulmonares bilaterales, menores de 4 mm. No se observa derrame pleural. No se observan linfonodos mediastínicos aumentados de tamaño. Corazón de tamaño normal. En cortes de abdomen superior se observan signos de daño hepático crónico y colelitiasis.

Impresión diagnóstica:
Sin hallazgos sugerentes de EPD. Signos de daño hepático crónico. Colelitiasis.